Tomografía computada de tórax
Hallazgos: Adecuada opacificacion de arteria pulmonar y de ramas principales. No identificando defectos de llene sugerentes de trombos. La relacion VD/VI es menor a 1. La aorta ascendente mide 29 mm, el tronco de la arteria pulmonar mide 23mm. Ateromatosis calcica de aorta torácica, con placa no calcificada polipoidea en el tercio medio del cayado aortico de superificie irregular de 11 mm de espesor. Árbol tráqueo-bronquial principal permeable. Con respecto a estudio previo han aumentado las opacidades de relleno alveolar y vidrio esmerilado bilaterales. Persisten opacidades lineales bilaterales supleurales, de aspecto secuelar, asociado a nódulos calcificados, el de mayor en el segmento posterior del LSD, mide 2 cm. No se observa derrame pleural. No se observa linfonodos mediastínicos aumentados de tamaño, algunos calcificados. Catéter venoso con extremo distal en vena cava superior. Corazón de tamaño normal. Sonda enteral con extremo distal en fondo gástrico ascendido. Hernia hiatal por delizamiento.
Impresión: Examen sin signos de tromboembolismo pulmonar Condensaciones parcheadas y opacidades en vidrio esmerilado bilaterales sugerentes de un compromiso infeccioso. Nódulos calcificados de aspecto secuelar. Ateromatosis aortica y de arterias coronarias. Trombo en el cayado aórtico Hernia hiatal.